Informe de TC de tórax

Antecedentes clínicos:
Sepsis severa. DHC.

Hallazgos:
Tráquea y bronquios permeables. Tubo traqueal bien situado. Secreciones en la tráquea. Derrame pleural bilateral leve, sin signos de tabicación. Atelectasia pasiva en los lóbulos inferiores asociado al derrame. No se observan focos de condensación. Aorta torácica y arteria pulmonar de calibre conservado. Corazón de tamaño normal. No se observan adenopatías hiliares o mediastínicas. Vía venosa con extremo en tronco venoso braquiocefálico izquierdo. Sonda enteral en el estómago. Estructura ósea sin lesiones destructivas.

Impresión:
Leve derrame pleural bilateral. Atelectasia e los lóbulos inferiores asociado al derrame.